Informe de TC de tórax
Hallazgos: Árbol traqueo-bronquial principal permeable. No se observa imágenes de condensación ni nódulos sospechosos. Nódulos centrolobulillares, algunos con distribución en “árbol en brote” en el segmento medial y lateral del lóbulo medio, asociado a engrosamiento de paredes bronquiales y algunas pequeñas imágenes parcheadas en vidrio esmerilado ipsilaterales y en el segmento posterior del lóbulo superior derecho, compatibles con bronquiolitis. Superficies pleurales y pericardio sin alteraciones. Corazón de tamaño normal. Grandes vasos mediastínicos de calibre y trayecto normales. Linfonodo para traqueal inferior izquierdo mide 8 mm. No se observa otros linfonodos aumentados de tamaño. No se observa lesiones óseas traumáticas ni infiltrativas evidentes.
Impresión diagnóstica: Cambios inflamatorios bronquiales y signos de bronquiolitis infecciosa en el lóbulo medio.